Antecedentes: Enfermedad de reflujo gastroesofágico, rinitis alérgica, focos de vidrio esmerilado. Se compara con examen de marzo de 2017.
Hallazgos: Vía aérea principal permeable. Persisten focos de vidrio esmerilado de distribución parcheada y predominio periférico en ambos pulmones, sin variaciones significativas en su distribución, además se han agregado algunos focos de relleno alveolar en los segmentos basales posteriores de los lóbulos inferiores. Un pequeño foco de relleno alveolar del segmento basal lateral del lóbulo inferior izquierdo se ha resuelto. El nódulo sólido de 4 mm del lóbulo inferior izquierdo no presenta cambios. No se observa nódulos sospechosos. No se observa derrame pleural. Grandes vasos mediastínicos de calibre conservado. Calcificaciones parietales aórticas y en troncos supraaórticos, con compromiso de la raíz aórtica y aorta ascendente. Corazón de tamaño y levemente aumentado. Extensas calcificaciones en el anillo mitral y en el plano valvular aórtico. Calcificaciones coronarias. No se observa derrame pericárdico. Linfonodos mediastínicos de tamaño normal. Tiroides aumentada de tamaño, con nódulos bilaterales, destacando un gran nódulo calcificado izquierdo que se extiende al mediastino superior, de aproximadamente 30 mm. Persiste nódulo subcutáneo en región pectoral derecha de 13 mm, con densidad de líquido, sin alteración del tejido circundante y sin cambios. Esqueleto torácico sin lesiones destructivas.
Impresión diagnóstica: Vidrio esmerilado y pequeños foco de relleno alveolar bilaterales, que por su características, plantean el diagnóstico diferencial de neumonía organizada. Signos de valvulopatía mitroaórtica. Pequeño nódulo pulmonar izquierdo estable en tamaño. Ateromatosis aortocoronaria. Bocio nodular.